Tomografía computada de tórax

Hallazgos:
Árbol traqueo-bronquial principal permeable. Pulmones sin imágenes de condensación ni nódulos mayores de 5 mm. Patrón de atenuación en mosaico pulmonar bilateral, con leve engrosamiento de las paredes bronquiales y menor número de estructuras vasculares en las áreas de menor densidad. Superficie pericárdica sin alteraciones, con leve cantidad de líquido. Engrosamiento pleuropulmonar apical bilateral. Derrame pleural laminar izquierdo. Corazón de tamaño normal. Grandes vasos mediastínicos algo elongados y de calibre normal. Placas de ateroma parcialmente calcificadas en el arco aórtico y aorta descendente, algunas de ellas de superficie irregular. Como variante anatómica la arteria carótida común izquierda nace del tronco arterial braquiocefálico derecho. No se observa linfonodos mediastínicos aumentados de tamaño. Adenopatía axilar derecha de 10 mm. Alteración difusa de la densidad ósea, con tenues imágenes osteolíticas, de aspecto secundario. Distensión del esófago torácico, con contenido líquido. Algunas imágenes nodulares mamarias derechas de hasta 18 mm. Nódulo tiroideo hipodenso derecho de 17 mm. Reservorio de quimioterapia en pared torácica izquierda, con extremo distal de catéter en vena cava superior.

Impresión:
Derrame pleural laminar izquierdo. Signos de bronquiolitis constrictiva. Nódulos mamarios derechos de aspecto neoplásico asociados a adenopatía axilar ipsilateral. Ateromatosis aórtica.